TOMOGRAFÍA COMPUTADA DE TÓRAX
HALLAZGOS: Vía aérea principal permeable. No se observa cambios significativos en las lesiones nodulares alveolares periféricas de los lóbulos superiores pero sí leve disminución de tamaño de los focos de condensación periféricos en el segmento apicoposterior del lóbulo superior izquierdo, del ubicado en el segmento basal posterior del lóbulo inferior derecho y del de la língula. Bandas atelectásicas bibasales. Derrame pleural laminar bilateral. Grandes vasos mediastínicos permeables. Dilatación de la arteria pulmonar de menor magnitud que examen previo. No se observa trombos en sus ramas principales. Corazón de tamaño conservado con prótesis mitral. Pericardio persiste con leve derrame. Electrodos epicárdicos en VD. Linfonodos mediastínicos, axilares e hiliares menores de 10 mm, sin cambios. Catéter central derecho con extremo distal en la unión cavoatrial. Cambios postquirúrgicos de esternotomía con alambres continuos en línea media. No se observa lesiones óseas destructivas.
IMPRESIÓN: Leve disminución de tamaño de los focos de condensación bilaterales.